INFORME DE TC DE TÓRAX
DESCRIPCIÓN DE HALLAZGOS: Árbol tráqueo bronquial principal permeable. Disminución de volumen de los segmentos mediales de ambos lóbulos superiores, língula y lóbulo medio, con aspecto de secuelas de neumonitis actínica. En el parénquima pulmonar no observo nódulos, ni áreas de condensación. Derrame pleural bilateral, de leve cuantía mayor a derecha. No se encontró realce de las hojas pleurales. En el mediastino se observa un aumento de la densidad del tejido adiposo del mediastino antero superior, posiblemente en el contexto post radioterapia, no encontrando adenopatías propiamente tal. Esófago torácico de características conservadas. Aorta con calcificaciones parietales, también presentes en plano valvular y las arterias coronarias. Corazón de tamaño normal. No observo derrame pericardico.
IMPRESIÓN: Derrame pleural bilateral. Cambios post actínicos pulmonares y mediastínicos.